Hallazgos: Tráquea y bronquios principales permeables, hay una pequeña cantidad de medio de contraste baritado presente en el tercio proximal de la tráquea que no compromete el calibre luminal. Se identifica así mismo una pequeña cantidad de medio de contraste impregnando un drenaje que ingresa por vía cervical izquierda, sin observar colecciones extraesofágicas de medio de contraste. En el mediastino supraaórtico, en ubicación paraesofágica derecha hay una pequeña colección aérea, que podría corresponder al sitio de filtración de medio de contraste desde el esófago hacia el drenaje ya descrito. A través del esófago torácico se observa cursando una sonda enteral, con extremo distal dirigido al abdomen. Tampoco se observa presencia de medio de contraste baritado en los espacios pleurales, los cuales presentan moderado derrame bilateral. Leve enfisema de las partes blandas cervicales a izquierda de franca menor cuantía respecto a tomografía computada previa. La aorta y la arteria pulmonar presentan calibre normal, hay escasas calcificaciones en la aorta. Las arterias coronarias y el plano valvular mitral. No hay derrame pericárdico. En el parénquima pulmonar llama la atención leve engrosamiento de los septos interlobulillares más evidente en ambos lóbulos superiores. Atelectasia pasiva de la porción dependiente de ambos campos pulmonares. No observo neumotórax.